Tomografía computada de tórax
Descripción de hallazgos: Tráquea y bronquios principales permeables. Tubo traqueal con extremo distal a 41 mm de la carina. Leve neumotórax derecho. Tubo de drenaje pleural con extremo distal en la región anterior del espacio pleural del lóbulo superior derecho. Atelectasia parcial de los lóbulos inferiores y del lóbulo medio. Leve engrosamiento septal del pulmón derecho. Leve derrame pleural derecho y moderado izquierdo, sin signos de loculación. No se observa derrame pericárdico. Corazón de tamaño normal. Grandes vasos mediastínicos de trayecto y calibre normales. Ateromatosis cálcica de la raíz aórtica, arco aórtico y aorta descendente. Placas no calcificadas de aspecto vulnerable en la aorta descendente. No se observa linfonodos mediastínicos aumentados de tamaño. Burbujas de gas aisladas en el mediastino inferior, posiblemente postquirúrgicas. No se observa colecciones mediastínicas delimitadas. Sonda enteral que ingresa por esofagostomía cervical lateral izquierda, con extremo distal avanzado a abdomen. Dos tubos de drenaje subxifoideos a con extremo distal en el tercio inferior del mediastino medio, paraesofágicos derechos. Esqueleto torácico sin lesiones traumáticas ni destructivas.
Impresión diagnóstica: Leve hidroneumotórax derecho. Moderado derrame pleural izquierdo. Atelectasia de lóbulos inferiores y lóbulo medio. Ateromatosis aórtica.